INFORME DE TC DE TÓRAX

DESCRIPCIÓN DE HALLAZGOS:
Tráquea parcialmente permeable y presenta lesiones nodulares, sésiles y pediculadas distribuidas en la región subglótica y superior del tórax. Las de mayor tamaño miden hasta 10mm, determinan una obliteración parcial del lumen transversal traqueal de hasta 60 % y se encuentran en la porción proximal de la tráquea. Secreciones en la tráquea. El bronquio fuente izquierdo vena imagen nodular que puede corresponder a secreciones dada su baja densidad. Multiples imágenes nodulares pulmonares bilaterales de mayor tamaño que en el estudio previo. Los nódulos son de contornos lobulados e irregulares, impresionan confluir y algunos de ellos están cavitados Los hallazgos se distribuyen de manera aleatoria con una leve predilección por los lóbulos inferiores. A modo de ejemplo uno de 20mm en segmento medial del LID (Imagen 187). No se observa foco de condensación pulmonar. Superficie pleural y pericárdicas de aspecto normal. Grandes vasos mediastínicos de calibre y trayecto normal. Ateromatosis calcificadas en arco aórtico Corazón de tamaño normal. No se observan linfonodos mediastínicos aumentados de tamaño. No se observa lesiones oseas infiltrativas ni traumáticas evidentes. Cambios degenerativos en columna dorsal.

IMPRESIÓN:
Lesiones traqueales nodulares, concordantes con el diagnóstico de papilomatosis laringotraqueal. Multiples imágenes nodulares pulmonares bilaterales, algunas de ellas cavitadas, de mayor tamaño que en estudio anterior, con características de una diseminación pulmonar de papilomatosis traqueobronquial.